Hallazgos: Se logra adecuado contraste a nivel de arteria pulmonar y ramas segmentarias. No se observan defectos de llene sugerentes de trombos. Arteria pulmonar a nivel de la bifurcación de calibre aumentado, mide 32 mm. Cámaras cardiacas de tamaño aumentado, la aurícula izquierda mide hasta 78 mm, Aorta de calibre y trayecto normales. Tubo endotraqueal con lumen distal a nivel de la carina, insinúandose a bronquio derecho. Pulmones de menor volumen, presentan múltiples focos de condensación y de relleno alveolar bilaterales, difusos, de predominio perihiliar y peribroncovascular, asociado a áreas mal delimitadas de vidrio esmerilado. Leve a moderado derrame pleural bilateral, mayor a derecha. No se observa neumotórax. Adenopatías mediastínicas paratraqueales inferiores, subcarinales y en ventana aorto pulmonar, hasta de 21 mm Incidentalmente se observa un engrosamiento parietal difuso de la vesícula, asociado a edema perivesicular. Sonda entral avanzada hacia estómago.
Impresión diagnóstica: Examen sin signos de tromboembolismo pulmonar. Extensos focos de condensación, relleno alveolar y áreas de vidrio esmerilado, inespecífico, asociado a adenopatías mediastínicas. Pueden estar en el contexto de un cuadro inflamatorio-infeccioso, edema pulmonar o hemorragia alveolar. Derrame pleural bilateral Cardiomegalia. Tronco pulmonar prominente, lo que puede corresponder a hipertensión pulmonar. Tubo endotraqueal en posición baja. Engrosamiento parietal difuso de la vesícula, que se sugiere evaluar dirigidamente